Informe de TC de tórax
Descripción de hallazgos: Vía aérea principal permeable. Cambios post inflamatorios en lóbulo superior derecho y lóbulo medio sin cambios. Nódulos pulmonares sin variaciones. Por ej. nódulo de 2 mm. en segmento medial de LM (img. 99). Nódulo de 3 mm. en segmento lingular (img.82). Opacidad nodular de 3 mm en segmento apical de LII (img. 82), sin cambios. No se observa derrame pleural. Corazón de tamaño normal. Grandes vasos mediastínicos de tamaño y calibre normal. Aumento del calibre de la arteria pulmonar ya conocido. Mide 35 mm. Linfonodos mediastínicos de similar tamaño que examen previo. Ninguno de ellos tiene más de 10 mm. Esqueleto torácico sin lesiones destructivas.
Impresión diagnóstica: Nódulos pulmonares sin cambios. Aumento de calibre de arteria pulmonar.